Informe de TC de tórax
Hallazgos: Árbol tráqueo-bronquial principal permeable. Área con opacidad en vidrio esmerilado de predominio periférico en segmento lateral de lóbulo medio y en segmento basal anterior del lóbulo inferior derecho. Además asocia zonas de reticulo escasos. Densidades centrolobulillares en vidrio esmerilado en lóbulos superiores compatibles con bronquiolitis respiratoria asociado al tabaco. Nódulo sólido en segmento apical derecho de 4mm (imagen 37). Nódulo poligonal paracisural en lóbulo medio, de aspecto de linfonodo, que mide 5mm (imagen 59). No se observan otros nódulos pulmonares sospechosos mayores a 3 mm. Grandes vasos mediastínicos de trayecto y calibre normal. Calcificación parietal de aorta prácticamente en toda su extensión. Calcificación arteria coronaria descendente anterior y válvula aórtica. Enfisema centrolobulillar leve. No se observa derrame pleural. No se observa linfonodos mediastínicos aumentados de tamaño. Corazón de tamaño normal. No observo derrame pericárdico. Dos lesiones hipodensas hepáticas, de 10x5 mm y 10 x98 mm, compatible con quistes de aspecto simple. Área de adelgazamiento cortical renal izquierdo en tercio medio, que puede corresponder a cicatriz renal, cuyo diagnóstico diferencial es un angiomiolipoma. Cálculos renales izquierdos el mayor de ellos de 2,5mm, todos no obstructivos.
Impresión diagnóstica: Opacidades en vidrio esmerilado compatibles con bronquiolitis respiratoria asociado a consumo de tabaco. Nódulo sólido de características indeterminadas apical derecho. Extensa ateromatosis aórtica. Ateromatosis coronaria. Nefrolitiasis izquierda no obstructiva. Lesiones hepáticas de aspecto quístico simple.